HALLAZGOS:
Árbol traqueo-bronquial permeable, con secreciones en bronquios principales y ramas segmentarias. Leve engrosamiento bronquial difuso. Masa cavitada de 37 mm localizada en segmento anterior del lóbulo superior izquierdo, que se extiende al tejido adiposo del mediastino anterior. Se observa múltiples nódulos pulmonares bilaterales distribuidos al azar, de distintos tamaños, los mayores miden 22 y 21 mm, ubicados en el lóbulo superior derecho, en contacto con pleura mediastínica y en el aspecto lateral de la pleura parietal. Enfisema pulmonar centroacinar moderado. Pericardio sin alteraciones. Corazón de tamaño normal. Extensas calcificaciones en arterias coronarias. Grandes vasos mediastínicos de calibre y trayecto normal. Tronco de la arteria pulmonar mide 26 mm. Aorta con múltiples placas de ateroma, varias hipodensas de superficie irregular en el arco y aorta descendente. Adenopatías hiliares derechas, que en conjunto miden 17 x 25 mm. Algunos linfonodos mediastínicos menores de 10 mm, de morfología redondeada. Esqueleto torácico sin lesiones óseas traumáticas ni destructivas. Nódulo hipodenso en el istmo tiroideo de 16 mm.

IMPRESIÓN DIAGNÓSTICA:
Múltiples nódulos pulmonares bilaterales y masa pulmonar del lóbulo superior izquierdo, compatibles con implantes secundarios. Adenopatías hiliares derechas. Enfisema pulmonar moderado. Ateromatosis aórtica coronaria. Nódulo tiroideo.